TC DE TÓRAX

HALLAZGOS:
Árbol traqueo-bronquial principal permeable. Pequeño bronquio accesorio para el segmento superior del LID, sin cambios. No se observan imágenes de condensación ni nódulos mayores de 4 mm. Superficies pleurales y pericardio sin alteraciones. Corazón y grandes vasos mediastínicos sin variaciones, persiste el desarrollo de circulación colateral secundaria a trombosis antigua de vena innominada. Ateromatosis aorto-coronaria. No se observan linfonodos mediastínicos aumentados de tamaño. Resto sin cambios.

IMPRESIÓN DIAGNÓSTICA:
Examen sin evidencias de diseminación intratrorácica.